Hallazgos:
Pulmones adecuadamente insuflados. Se observa nódulo calcificado de 7 mm en relación a cisura menor, de aspecto benigno. Tenue enfisema paraseptal en lóbulo inferior derecho. Se observan al menos seis quistes de aspecto enfisematoso en ambos campos pulmonares, de hasta 13 mm. Vasos mediastínicos de calibre conservado. La arteria pulmonar mide 27 mm, la aorta ascendente 38 mm y la descendente 27 mm. Se observa origen común de arteria carótica izquierda y tronco braquiocefálico (arco bovino), como variante anatómica. Calcificaciones parietales aórticas y de arterias coronarias. Corazón de tamaño normal. Pleura y pericardio sin alteraciones. En porción visible de glándula tiroides, se observa en el lóbulo izquierdo, masa ligeramente hipodensa, bien definida, de 79 mm de diámetro transverso 62 mm anteroposterior, que desplaza lateralmente la tráquea y disminuye su calibre levemente, contacta vasos supraaórticos, teniendo como límite inferior el aorco aórtico. No impresiona invadir estructuras adyacentes. No se observan linfonodos mediastínicos, hiliares ni parietales aumentados de tamaño. Estructura ósea sin hallazgos significativos.

Impresión diagnóstica:
Masa tiroidea izquierda. Leve enfisema pulmonar Ateromatosis aórtica y coronaria.